Tomografía computada de tórax

Hallazgos:
Artefacto de movimiento respiratorio que degrada la calidad de la imagen. Gran masa de partes blandas de aspecto adenopático que ocupa principalmente el mediastino medio y las regiones hiliares, lateralizado a derecha, que mide 130 x 55 x 50 mm en sus ejes principales craneocaudal, anteroposterior y transverso. Comprime y desplaza hacia la izquierda la tráquea. Compromiso compresivo de bronquios para el lóbulo medio e inferior, con atelectasias secundarias en esos lóbulos. Podría comprometer las arterias y venas pulmonares o la vena cava superior. Extensas adenopatías y masas mediastínicas e hiliares asociada a la masa principal descrita anteriormente. Condensación de segmento basal LID ¿ foco hemorrágico - infeccioso? Múltiples nódulos pulmonares bilaterales , de predominio derecho, de distintos tamaños y contornos lobulados. Importante engrosamiento del intersticio axial y periférico de predominio a derecha, Derrame pleural derecho moderado sin signos de tabicación. Corazón impresiona de tamaño normal, cambios postquirúrgicos de recambio valvular. Leve cantidad de líquido pericárdico. Adenopatía de 22 x 14 mm de diámetro cadena mamaria interna derecha Cambios postquirúrgicos esternales. Esqueleto torácico sin lesiones traumáticas ni infiltrativas evidentes. Masa cervical inferior derecha 40 x 28 mm y adenopatías bilaterales. Adenopatías subdiafragmáticas y retrocrurales. Edema de la pared torácica.

Impresión:
Gran masa mediastínicas de aspecto neoplásico asociada a múltiples adenopatías mediastínicas, hiliares, cervicales. Considerar como primera posibilidad proceso linfoproliferativo Múltiples nódulos pulmonares bilaterales de aspecto de diseminación secundaria. Engrosamiento septal bilateral, mayor a derecha. Foco condensación LID que puede corresponder a foco de hemorragia/infarto o infección. Derrame pleural derecho moderado.